TC DE TÓRAX

HALLAZGOS:
Examen técnicamente adecuado, con buena opacificación de la arteria pulmonar y sus ramas. No se identifica defectos de lleno en las ramas de la arteria pulmonar compatibles con trombos. Tronco de la arteria pulmonar de 25 mm de diámetro. Corazón de tamaño normal, con relación VD/ VI menor a 1. Pericardio sin alteraciones. Restantes vasos mediastínicos de trayecto y calibre normal. No se identifica linfonodos mediastínicos aumentados de tamaño. Superficies pleurales sin alteraciones. Tráquea y bronquios principales permeables. No se observa imágenes de condensación ni nódulos sospechosos. Esqueleto torácico sin lesiones traumáticas ni destructivas. Divertículos de colon sin signos de complicación. Nódulo hipodenso cortical renal derecho de 16 mm, posiblemente quiste.

IMPRESIÓN:
Examen sin evidencia de tromboembolismo pulmonar.